TC de tórax

Descripción de hallazgos:
Examen técnicamente adecuado, con opacificación apropiada de la arteria pulmonar y sus ramas. No se observan defectos de llenado en la circulación arterial pulmonar compatibles con trombos. Tronco de la arteria pulmonar de 26 mm de diámetro. Corazón de tamaño conservado, no se observan derrame pericárdico. Gruesas calcificaciones pericárdicas difusas. Aorta y vena cava superior de calibre normal. Ateromatosis aórtica y de troncos arteriales supraórticos. Árbol traqueo-bronquial principal permeable. Leve dilatación bronquial cilíndrica los lóbulos inferiores. Marcada disminución de la extensión y distribución del compromiso pulmonar bilateral, actualmente sólo hay tenues opacidades en vidrio esmerilado parcheadas en todos los lóbulos pulmonares, algunas bandas parenquimatosas y no se observan focos de condensación. No ha aparecido derrame pleural ni neumotórax. No se observan linfonodos aumentados de tamaño. Catéter venoso central de inserción periférica derecha con extremo distal en vena cava superior. Aumento difuso de tamaño de la glándula tiroides, con nódulos y calcificaciones a izquierda. Resto del estudio no ofrece nuevos hallazgos relevantes que consignar.

Impresión:
Examen sin evidencias de tromboembolismo pulmonar. Neumonía multifocal en regresión. Calcificaciones pericárdicas difusas. Bocio nodular. Resto del estudio sin cambios.